Informe de TC de tórax
Descripción de hallazgos: Árbol traqueo-bronquial principal permeable. Masa sólida pulmonar en la región medial del LII mal delimitada que se extiende desde los cuerpos vertebrales de T5 a T9, de contornos irregulares, polilobulada, con cavitación excéntrica, que envuelve parcialmente el aspecto lateral izquierdo de la aorta descendente, sin presentar plano de clivaje claro con su pared, rodea la vena pulmonar inferior izquierda, amputa la arteria lobar inferior y contacta la superficie pleural posterior. Además determina significativa disminución de calibre de los bronquios segmentarios del lóbulo inferior y se extiende hasta el hilio pulmonar. Nódulos sólidos de 6 mm (imagen 132) en segmento superior de LID y de 4 mm (imagen 84) en segmentos posterior de LSD y basal anterior del lóbulo inferior derecho (imagen 189). También se observa nódulos pulmonares sólidos a izquierda, mayor de 4 mm en el segmento anterior del lóbulo superior (imagen 123). Área en vidrio esmerilado de morfología trapezoidal en la región central del LSD. Engrosamiento del intersticio axial y septal en el pulmón derecho, más marcado en el lóbulo superior y en el lóbulo medio. Derrame pleural leve a izquierda. Corazón de tamaño normal. Leve derrame pericárdico. Calcificaciones coronarias. Grandes vasos mediastínicos de calibre y trayecto normales. Múltiples adenopatías supraclaviculares bilaterales, escalenas izquierdas, prevasculares, subaórticas, paratraqueales inferiores bilaterales, subcarinales, paracardíacas derechas e hiliares bilaterales de hasta 16 mm. No se observan lesiones traumáticas. Tenue alteración difusa de la densidad ósea, con pequeñas imágenes osteolíticas y otras osteoblásticas, que pudiera ser infiltrativa.
Impresión: Masa pulmonar del lóbulo inferior izquierdo de aspecto neoplásico. Nódulos pulmonares bilaterales y adenopatías supraclaviculares, mediastínicas e hiliares bilaterales, de aspecto secundario. Compromiso intersticial del pulmón derecho, que puede corresponder a edema o linfangitis. Leve derrame pleural izquierdo y leve derrame pericárdico.